Hallazgos:
Vía aérea principal permeable, con leve engrosamiento bronquial difuso. No se observan focos de condensación. Pequeño nódulo en vidrio esmerilado del 5 mm en segmento posterior del lóbulo superior derecho, inespecífico. Enfisema centrolobulillar y bula apical en lóbulo superior derecho, sin cambios. Mínimo engrosamiento liso de las hojas pleurales en lóbulo inferior izquierdo y atelectasia subsegmentaria en lóbulo inferior izquierdo. Aorta ascendente, arco y segmento proximal de la aorta descendente aumentados de calibre, con diámetro máximo de 45 mm en aorta ascendente. Se ha instalado una endoprótesis aórtica, con sitio de anclaje en antiguo anillo metálico de prótesis biológica (VIV, la cual impresiona algo desplazado hacia la aorta ascendente. En este estudio no gatillado se aprecia aparente sello incompleto del antiguo anillo protésico, con imagen sugerente de leak para valvular. El origen de los vasos y ambos senos coronarios se observa permeables. Tronco de la arteria pulmonar de calibre normal. Corazón de tamaño global normal, con dilatación ventricular izquierda. Pericardio sin alteraciones. No se identifican colecciones ni neumomediastino. No se observan linfonodos mediastínicos aumentados de tamaño. Catéter venoso central con extremo distal en vena cava superior. No se observan lesiones óseas destructivas en el esqueleto torácico. Espondilosis dorsal.

Impresión:
Endoprótesis valvular aórtica sobre prótesis biológica antigua (VIV) que impresiona algo desplazada hacia distal e imagen sugerente de leak paravalvular en relación al anillo protésico antiguo. Estudio sin compromiso infeccioso evidente en el tórax. Dilatación de la aorta ascendente, arco y descendente proximal. Leve dilatación ventricular izquierda. Enfisema pulmonar moderado, estable.